TOMOGRAFÍA COMPUTADA DE TÓRAX
ANTECEDENTES CLÍNICOS: CA de próstata. Control. Se cuenta con tomografía de febrero de 2017 para comparar.
HALLAZGOS: Tráquea y bronquios permeables. No se observan focos de condensación. Pequeño nódulo pulmonar en el lóbulo inferior derecho, sin cambios al comparar con estudio previo (imagen 168). No se observa aparición de otros nódulos. No se observa derrame pleural. Aorta torácica y arteria pulmonar de calibre conservado. Corazón de tamaño normal. No se observan adenopatías hiliares o mediastínicas. Vía venosa con extremo en vena cava superior. Persiste el extenso compromiso óseo esclerótico compatible con metástasis sin cambios significativos.
IMPRESIÓN: Pequeño nódulo pulmonar derecho sin variaciones. Compromiso óseo secundario también sin variaciones.